Descripción de hallazgos: Examen técnicamente adecuado con buena opacificación del tronco pulmonar y sus ramas. Tromboembolismo pulmonar de aspecto agudo de las arterias del segmento basal posterior derecho, anterior del lóbulo superior izquierdo, lingular superior y basal anteromedial izquierdo. El tronco la arteria pulmonar mide 28 mm. Corazón aumentado de tamaño a expensas de ambos ventrículos, con relación VD / VI mayor a 1. Catéter venoso central yugular derecho, con extremo distal en unión cavo atrial. Adyacente a su extremo distal se observa una imagen hipodensa irregular que ocupa parte de la vena cava superior, cava inferior y aurícula derecha, de aproximadamente 30 x 40 x 20 mm. Grandes vasos mediastínicos de trayecto normal. Ateromatosis calcificada aórtica y de vasos supraaórticos. No se observan linfonodos mediastínicos ni hiliares aumentados de tamaño. Leve derrame pleural bilateral, laminillar. Tráquea y bronquios principales permeables, con algunas impactaciones mucosas distales. Atelectasias subsegmentarias bibasales y algunas imágenes de condensación periféricas sugerentes de áreas isquémico-hemorrágicas. Nódulos pulmonares bilaterales, de hasta 9 mm en el segmento anterior del lóbulo superior izquierdo (imagen 78). Esqueleto torácico sin evidencia de lesiones de aspecto agresivo.
Impresión: Tromboembolismo pulmonar bilateral multisegmentario, con signos de sobrecarga ventricular derecha. Se acompaña de atelectasias subsegmentarias e imágenes pequeñas sugerentes de infartos pulmonares. Imagen hipodensa en la unión cavo atrial adyacente al extremo distal del catéter venoso central, sugerente de trombo intracavitario. Nódulos pulmonares bilaterales, de aspecto determinado. Cardiomegalia. Leve derrame pleural bilateral, laminillar. Ateromatosis aórtica y de vasos supraaórticos, severa. Se sugiere controlar.